DESCRIPCIÓN DE HALLAZGOS:
Árbol traqueo-bronquial principal permeable. No se observa imágenes de condensación. Nódulo en vidrio esmerilado de 4 mm ubicado en el segmento apical de LSD (Imagen 79), inespecífico. Nódulo calcificado de 2 mm en el segmento basal posterior del LID, benigno. No se observa otros nódulos. Superficies pleurales y pericardio sin alteraciones. Corazón de tamaño normal. Grandes vasos mediastínicos de calibre y trayecto normales. No se observa linfonodos mediastínicos ni axilares aumentados de tamaño. Esqueleto torácico sin lesiones traumáticas ni infiltrativas evidentes. Signos de tiroidectomía total. Nódulo suprarrenal izquierdo sólido de 7 mm (UH 30).

IMPRESIÓN:
Pequeño nódulo suprarrenal izquierdo.